Hallazgos:
Árbol traqueo bronquial principal permeable. No se identifican focos de condensación, de vidrio esmerilado ni nódulos sospechosos. Cisuras accesorias incompletas en lóbulos superior e inferior derechos y lóbulo superior izquierdo, como variante anatómica. No se observa derrame pleural ni neumotórax. Corazón de tamaño normal. No se observa derrame pericárdico. Grandes vasos mediastínicos de calibre normal. El tronco de la arteria pulmonar mide 28 mm. No se observan adenopatías mediastínicas. No se observan lesiones óseas de aspecto agresivo. Disminución difusa de la densidad hepática.

Impresión diagnóstica:
Tomografía computada de tórax sin hallazgos patológicos. Esteatosis hepática difusa.